TC de tórax
Hallazgos: Tráquea y bronquios permeables, de calibre normal. Leve engrosamiento bronquial bilateral. Atelectasia parcial en el lóbulo inferior izquierdo. No se observan focos de condensación ni derrame pleural. Aumento de atenuación en vidrio esmerilado con patrón en mosaico, que impresiona en contexto de la hipoinsuflación y redistribución vascular. Grandes vasos del mediastino de trayecto y calibre conservado. Placas de ateroma calcificadas en la pared aórtica, tronco supraaórtico y arterias coronarias. Corazón aumentado de tamaño a expensas de las cavidades izquierdas. Leve derrame pericárdico. Linfonodos mediastínicos e hiliares dentro de límites normales. No se identifican lesiones óseas.
Impresión diagnóstica: Examen sin hallazgos sugerentes de un compromiso infeccioso pulmonar. Atelectasia parcial en el lóbulo inferior izquierdo. Cardiomegalia. Leve derrame pericárdico.